Informe de TC de tórax

Hallazgos:
Vía aérea principal permeable. Tubo traqueal a 50 mm de la carina. No se observa focos de condensación. Atelectasia parcial del lóbulo inferior derecho. Ha disminuido de tamaño y atelectasia del lóbulo inferior izquierdo, actualmente sólo compromete el segmento basal posterior. Ha aparecido una opacidad pulmonar nodular focal de aproximadamente 14 mm en el segmento medial del lóbulo medio, rodeada de vidrio esmerilado. Mínimo derrame pleural derecho. Grandes vasos mediastínicos permeables. By-pass carótido - subclavio izquierdo permeable, de calibre conservado. Endoprótesis aórtica desde el arco distal hasta la aorta descendente torácica a la altura del seno coronario, sin variaciones. No se observa colecciones periprotésica. El falso lumen por fuera de la prótesis se encuentra trombosado. No se observa nuevos flap de disección. Orígenes de los troncos supraaórticos permeables. Corazón de tamaño normal, no se observa derrame pericárdico. No se observa adenopatías ni colecciones en el mediastino. Sonda enteral avanzada a abdomen. Leve enfisema de partes blandas de la pared torácica inferior derecha. No se observa lesiones destructivas en el esqueleto torácico. Leve disminución de altura anterior de cuerpos vertebrales dorsales medios. Catéter yugular derecho con extremo distal en aurícula derecha. Catéter yugular izquierdo con extremo distal en vena innominada.

Impresión:
Atelectasia parcial del lóbulo inferior derecho. Disminución de tamaño de la atelectasia basal izquierda. Aparición de opacidad focal periférica en el lóbulo medio, que puede ser de origen inflamatorio. Mínimo derrame pleural derecho.